Tomografía computada de tórax
Descripción de hallazgos: La raíz aórtica es de morfología tricúspide. Se identifica un engrosamiento no calcificado de la comisura anterior izquierda, compatible con fusión de velos. Se observa un área de apertura valvular en sístole de 5.26 cm cuadrados y una pequeña área de apertura en diástole de 0.2 cm cuadrados. Medidas de la aorta: Segmento Medida (mm) Anillo valvular aórtico 26 Porción sinusal 49 Unión sino-tubular 35 Aorta ascendente proximal 45 Aorta ascendente distal 31 Arco aórtico transverso 31 Arco aórtico distal 24 Istmo 26 Aorta descendente 25 Aorta infradiafragmática 24 Aorta a la altura del tronco celíaco 24 Aorta a la altura de la arteria mesentérica superior 18.6 Aorta a la altura de las arterias renales 18 Aorta infrarrenal 17 Análisis del ventrículo izquierdo: El ventrículo izquierdo en 3 cámaras tiene un diámetro diastólico de 47 mm y sistólico de 26 mm. La pared septal mide 15 mm y la pared posterior 10 mm. Tronco de la arteria pulmonar de 25 mm de diámetro. Corazón de tamaño normal. Linfonodos mediastínicos de tamaño normal. Superficies pleurales y pericardio sin alteraciones. Árbol traqueo-bronquial principal permeable. Pulmones adecuadamente insuflados, sin imágenes de condensación ni nódulos. Esqueleto torácico sin lesiones.
Impresión diagnóstica: Aorta bicúspide funcional por fusión de los velos anterior e izquierdo. Dilatación de la aorta ascendente, de discreto mayor tamaño (2mm) respecto al examen previo del 2011. Hipertrofia del ventrículo izquierdo.